Informe de TC de tórax
Descripción de hallazgos: Tráquea y bronquios permeables, de calibre normal. Engrosamiento bronquial bilateral. Enfisema pulmonar centro lobulillar mayor en los lóbulos superiores. No se observan focos de condensación. Adyacente a la cisura mayor izquierda se observan dos nódulos de 3 y 5 mm. de diámetro, que posiblemente correspondan a linfonodos intrapulmonar. Nódulo de 3 mm. en el segmento basal lateral del lóbulo inferior derecho. Escasas opacidades lineales irregulares en las bases pulmonares. Grandes vasos de trayecto normal. Dilatación de aorta ascendente con diámetro de 42 mm. Gruesas placas de calcio en la válvula aórtica. Escasas placas de calcio en la raíz aórtica. Ateromatosis cálcica del cayado aórtico y aorta descendente. Arterio-esclerosis coronaria. Corazón de tamaño normal. Linfonodos hiliares y mediastínicos de tamaño normal. Pequeña hernia hiatal por deslizamiento. Calcificaciones en el espesor del páncreas sospechoso de una pancreatitis crónica.
Impresión: Enfisema pulmonar. Pequeños nódulos pulmonares, posiblemente un hallazgo benigno. Valvulopatía aórtica. Dilatación de aorta ascendente. Arterio-esclerosis aórtica y coronaria.